TOMOGRAFÍA COMPUTADA DE TÓRAX

HALLAZGOS:
Examen técnicamente adecuado, con buena opacificación de la arteria pulmonar y sus ramas. No se observan defectos de llene en el árbol arterial pulmonar compatibles con trombos. Tronco de la arteria pulmonar de 33 mm de diámetro. Cámaras cardiacas de tamaño conservado, con relación VD/VI < 1. Calcificaciones coronarias. No se observa derrame pericárdico. Vasos supraaórticos de trayecto tortuoso. La arteria carótida común izquierda se une al tronco braquiocefálico derecho, como variante. Aorta ascendente de 40 mm de diámetro en este estudio no gatillado. Ateromatosis parcialmente calcificada de vasos supraaórticos y aorta. Adenopatías paratraqueales superiores e inferiores derechas de hasta 11 mm y la cadena mamaria interna derecha de hasta 9 mm. Extenso engrosamiento nodular sólido pleural derecho, con compromiso de su superficie parietal, mediastínica y diafragmática, que realza de forma homogénea con el medio de contraste. Invade por contigüidad músculos intercostales, serrato anterior y dorsal ancho derechos y contacta de forma estrecha la superficie pericárdica a derecha . Se asocia a mínimo derrame pleural ipsilateral. Árbol traqueo-bronquial principal permeable, con menor calibre del bronquio principal, lobares y segmentarios a derecha, por compresión secundaria. Tenue vidrio esmerilado bilateral, de predominio peribroncovascular, con aspecto en mosaico. A derecha se asociada a engrosamiento septal liso. No se observan focos de condensación. Esqueleto torácico sin lesiones de aspecto agresivo. En las porciones visibles del abdomen se identifican signos de daño hepático crónico y leve dilatación de la vía biliar de hasta 11 mm, sin factor obstructivo evidente.

IMPRESIÓN DIAGNÓSTICA:
Examen sin evidencias de tromboembolismo pulmonar. Extenso engrosamiento nodular pleural derecho, de aspecto neoplásico, con invasión de la musculatura torácica derecha y posiblemente del pericardio, que determina estenosis parcial de la vía aérea a derecha. Mínimo derrame pleural derecho. Adenopatías mediastínicas y en cadena mamaria interna derecha. Dilatación del tronco de la arteria pulmonar y de la aorta ascendente. Leve ateromatosis aortocoronaria y de vasos supraaórticos. Signos de daño hepático crónico. Dilatación de la vía biliar, sin factor obstructivo evidente.